TOMOGRAFÍA COMPUTADA DE TÓRAX
HALLAZGOS: Árbol traqueo-bronquial principal permeable. No se observan focos de condensación ni nódulos sospechosos. Atelectasias subsegmentarias basales izquierdas. No se observa derrame pleural ni neumotórax. Corazón de tamaño normal. Superficies pleurales y pericardio sin alteraciones. Grandes vasos mediastínicos de calibre y trayecto normales. No se observan linfonodos mediastínicos aumentados de tamaño. Leve aumento de la densidad y enfisema subcutáneo de las partes blandas cervicales izquierdas. No se observan colecciones. Esqueleto torácico sin lesiones destructivas evidentes. Fractura antigua con signos de consolidación del tercer arco costal anterior izquierdo. Escaso contenido hiperdenso estómago.
IMPRESIÓN: Leves cambios inflamatorios y enfisema subcutáneo cervical izquierdo.